Informe de TC de tórax
Hallazgos: Aorta ascendente, arco aórtico y aorta descendente permeables, con placas de ateroma calcificadas. Las medidas de la aorta son las siguientes: Segmento Medida (mm) Anillo valvular aórtico 24 Porción sinusal 27 Unión sino-tubular 26 Aorta ascendente proximal 30 Aorta ascendente distal 28 Arco aórtico transverso 22 Istmo 18 Aorta descendente 22 Aorta a nivel de la crura diafragmática 21 Troncos supraaórticos permeables, con cambios ateromatosos en las porciones visibles. Enfermedad ateromatosa coronaria de tres vasos. Corazón de tamaño normal. Válvula aórtica de morfología tricúspide. Calcificaciones en el plano valvular mitral. Calcificaciones en la válvula aórtica. Marcapasos unicameral con electrodo en el ápex del ventrículo derecho. Tronco de la arteria pulmonar de 23 mm de diámetro. Estenosis de la vena braquiocefálica izquierda, con presencia de circulación colateral a través de venas intercostales hacia el sistema ácigos-hemiácigos. Linfonodos mediastínicos de tamaño conservado. No se observa derrame pleural. Árbol traqueo-bronquial principal permeable. Pulmones adecuadamente insuflados, sin imágenes de condensación. Escasa panalización asociado retículo intralobulillar y algunas bronquiolectasias por tracción en el aspecto posterior de los lóbulos inferiores, sin un claro gradiente hacia las bases. Nódulo pulmonar de 4 mm en el segmento anterior del LSD. Esqueleto torácico sin lesiones.
Impresión: Enfermedad ateromatosa coronaria de tres vasos. Ateromatosis aórtica. Calcificaciones en el plano valvular mitral y calcificaciones en la válvula aórtica. Secuelas de trombosis con estenosis de la vena braquiocefálica izquierda. Signos de enfermedad pulmonar intersticial con patrón de posible UIP. Nódulo pulmonar de naturaleza indeterminada.